Tomografía computada de tórax

Descripción de hallazgos:
Árbol tráqueo-bronquial principal permeable. Pulmones sin imágenes de condensación ni nódulos de aspecto sospechoso. Superficies pleurales y pericardio sin alteraciones. Corazón de tamaño normal. Grandes vasos mediastínicos de trayecto y calibre normales. No se observa linfonodos mediastínicos aumentados de tamaño. Linfonodo axilar izquierdo calcificado. Esqueleto torácico sin lesiones destructivas. Hernia diafragmática posterior derecha con contenido adiposo.

Impresión:
Sin evidencia de diseminación en el tórax de primario conocido.